INFORME DE TC DE TÓRAX
HALLAZGOS: El árbol tráqueo-bronquial principal se observa permeable. Las estructuras vasculares mediastínicas no presentan alteraciones. Camaras cardiacas de tamaño normal. No se observa linfonodos mediastínicos aumentados de tamaño. Nódulo subpleural de 4 mm de diámetro en el segmento basal lateral del lóbulo inferior izquierdo. Nódulo subpleural de 4 mm de diámetro en el segmento superior del lóbulo inferior izquierdo. Nódulo subpleural de 2 mm en el segmento basal posterior del lóbulo inferior izquierdo. Opacidad nodular de 6 mm de diámetro en el segmento superior del lóbulo inferior derecho.
IMPRESIÓN: Pequeños nódulos pulmonares subpleurales en el lóbulo inferior izquierdo, posiblemente corresponden a linfonodos intrapulmonares, Nódulo de naturaleza indeterminada en el segmento superior del lóbulo inferior derecho.